Informe de TC de tórax
Antecedentes clínicos: Hepatocarcinoma. Estudio de diseminación.
Descripción de hallazgos: Tráquea y bronquios permeables. Atelectasia en el segmento anterior del lóbulo superior derecho, sin evidencias de lesiones endobronquiales. No se identifican focos de condensación o nódulos sospechosos. Mínimo derrame pleural derecho. Grandes vasos y corazón de tamaño normal. Placas de calcio en la pared aórtica y arterias coronarias. Linfonodos hiliares y mediastínicos nódulo de tamaño normal. Estructura ósea sin lesiones destructivas o infiltrativas.
Impresión: Examen sin hallazgos sugerentes de diseminación en el tórax. Mínimo derrame pleural derecho. Atelectasia del segmento anterior del lóbulo superior derecho.